TOMOGRAFÍA COMPUTADA DE TÓRAX
HALLAZGOS: Examen técnicamente adecuado, con buena opacificación de la arteria pulmonar y sus ramas. No se observan defectos de llene en el árbol arterial pulmonar compatibles con trombos. Tronco de la arteria pulmonar de 26 mm de diámetro. Cámaras cardiacas de tamaño conservado, con relación VD/VI < 1. Liquido pericárdico en limite normal alto. Grandes vasos mediastínicos sin alteraciones. No se observan linfonodos mediastínicos aumentados de tamaño. Árbol tráqueo-bronquial principal permeable. Tubo traqueal a 39 mm de la carina. Focos de condensación y atelectasia pasiva en ambos lóbulos inferiores. Otro foco en el segmento posterior del LSD. Se observa regresión significativa de los focos de condensación descritas en estudio previo. Nódulo de 7 mm en lóbulo medio. Opacidades parchadas bilaterales en vidrio esmerilado. Derrame pleural bilateral leve. Esqueleto torácico sin evidencias de lesiones traumáticas o infiltrativas. Catéter venoso central derecho con extremo en auricula derecha. Sonda enteral con extremo en estómago.
IMPRESIÓN DIAGNÓSTICA: Examen sin evidencias de tromboembolismo pulmonar. Control de focos de condensación posiblemente de naturaleza infecciosa que muestran en este estudio regresión significativa, con presencia actual de focos de condensación y atelectasia pasiva bilaterales. Derrame pleural bilateral leve. Nódulo pulmonar derecho de naturaleza indeterminada.